Informe de TC de tórax
Hallazgos: Derrame pleural derecho moderado, sin signos de organización y derrame pleural izquierdo leve, ambos sin variaciones significativas. Neumotórax laminar derecho. Persiste atelectasia parcial de los lóbulos inferiores. Pequeños nódulos tiroideos hipodensos. Vasos mediastínicos y corazón sin cambios. Varices adyacentes al esófago distal. No se observa adenopatías. Resto sin cambios significativos.